Descripción de hallazgos: Árbol traqueo-bronquial principal permeable. Atelectasia subsegmentarias basales de los lóbulos inferiores. No se observa imágenes de condensación ni nódulos de aspecto sospechoso. Superficies pleurales sin alteraciones, sin derrame. Pericardio fino. Calcificaciones coronarias y stent coronario. Corazón de tamaño normal. Gruesas calcificaciones del anillo mitral y de los velos de la válvula aórtica. Grandes vasos mediastínicos de trayecto y calibre conservados. Leve ateromatosis calcificada aórtica. No se observa linfonodos mediastínicos aumentados de tamaño. Esqueleto torácico sin lesiones traumáticas significativas. Nódulos tiroideos bilaterales, uno de 6 mm parcialmente calcificado en el lóbulo derecho. HALLAZGOS: Sin evidencias de diseminación secundaria. Ateromatosis aortocoronaria. Nódulos tiroideos.